Descripción de hallazgos:
Examen técnicamente adecuado, con buena opacificación de la arteria pulmonar y sus ramas. No se observan defectos de llene endovasculares en el árbol arterial pulmonar compatibles con trombos. Tronco de la arteria pulmonar de 24 mm de diámetro. Relación VD/VI < 1. Ambos valores en rango normal. Múltiples placas ateromatosas calcificas en el trayecto aórtico. Linfonodos mediastínicos de tamaño normal. Corazón de tamaño normal. Superficies pleurales y pericardio sin alteraciones. Árbol traqueo-bronquial principal permeable. Pulmones adecuadamente insuflados, con signos de enfisema centrolubulillar de los lóbulos superiores de ambos pulmones, de predominio a derecha. Ascenso diafragmático izquierdo. Esqueleto torácico sin lesiones.

Impresión:
Estudio sin evidencias de tromboembolismo pulmonar. Enfisema centrolobulillar de ambos lóbulos superiores, de predominio a derecha. Ascenso diafragmático izquierdo.